Tomografía computada de tórax

Hallazgos:
Árbol tráqueo-bronquial principal permeable. Extensas áreas de parenquima pulmonar hipodenso y con disminución de vascularizacion, asociado a opacidades parcheadas en vidrio esmerilado, engrosamiento intersticial reticular, bandas atelectásicas subsegmentarias y bronquiolectasis por tracción, predominio en lóbulos superiores y tercio medio. Bronquiectasias cilindricas en LII. Estos hallazgos no ha presentado variaciones significativas con respecto a estudio previo. Grandes vasos mediastínicos de trayecto y calibre normal. Ateromatosis cálcica aórtica y arterias coronarias. No se observa derrame pleural. No se observa linfonodos mediastínicos aumentados de tamaño.

Impresión:
Compromiso difuso pulmonar con patrón de bronquiolitis obliterativa. Ateromatosis aórtica y de las arterias coronarias.